Informe de TC de tórax
Descripción de hallazgos: Examen limitado por hipoinsuflación pulmonar y artefacto por movimiento. Traquea y vía aérea principal permeable. Opacidad en vidrio esmerilado en patrón en mosaico que
Impresión diagnóstica: Nódulo pulmonar en el segmento apicoposterior del lóbulo superior izquierdo de 4 mm, subpleural. Nódulo de 5 mm en el segmento basal posterior del lóbulo inferior izquierdo. Leve enfisema paraseptal bilateral de predominio posterior. No se identifica derrame pleural ni neumotórax. Grandes vasos mediastínicos de configuración habitual, con placas ateromatosas calcificadas aórticas y coronarias. No se identifican linfonodos mediastínicos aumentados de tamaño. Tamaño cardiaco de normal, sin observarse derrame pericárdico. CONCLUSION TOMOGRAFICA Nódulos pulmonares izquierdo de naturaleza indeterminada.} Enfisema paraseptal leve bilateral. Ateromatosis cálcica aórtico coronaria.